TC de tórax

Descripción de hallazgos:
Árbol tráqueo-bronquial principal permeable. Grandes vasos mediastínicos de trayecto y calibre normal. Pulmones bien insuflados, sin imágenes de condensación. En el presente control no se observan nódulos pulmonares No se observa derrame pleural. No se observa linfonodos mediastínicos aumentados de tamaño. Corazón de tamaño normal. Glándula tiroides aumentada de tamaño

Impresión diagnóstica:
Bandas atelectásicas basales derechas. Regresión de los nódulos visualizados en estudios previos.